Descripción de hallazgos: Examen técnicamente adecuado, con buena opacificación de la arteria pulmonar y sus ramas principales. Pequeño defecto de llene de una arteria subsegmentaria para el segmento superior del lóbulo inferior izquierdo . Restante territorio arterial pulmonar permeable, sin imágenes sugerentes de trombos. Leve derrame pleural derecho de 11 mm de espesor. Atelectasias en segmentos basales posteriores de ambos lóbulos inferiores, mayor a derecha. Corazón de tamaño normal. Con relación VD/ VI menor a 1. Grandes vasos mediastínicos de calibre trayecto normales. No se visualizan adenopatías mediastínicas. Esqueleto torácico sin lesiones de aspecto destructivo ni infiltrativo evidentes.
Impresión: Defecto de llene en una rama subsegmentaria en lóbulo inferior izquierdo, que dado antecedentes puede corresponder a un tromboembolismo pulmonar, sin signos de sobrecarga ventricular derecha. Leve derrame pleural derecho y atelectasias subsegmentarias bibasales.